TC DE TÓRAX
HALLAZGOS: Árbol tráqueo-bronquial principal permeable. Pulmones bien insuflados, sin imágenes de condensación ni nódulos mayores de 3 mm. En segmento anterior del LSD se identifica imagen lineal calcificada de 8 mm, asociada a líneas irregulares, que impresionan de origen cicatricial. No se observa derrame pleural. No se observa linfonodos mediastínicos aumentados de tamaño. Grandes vasos mediastínicos de trayecto y calibre normal. Corazón de tamaño normal.
IMPRESIÓN: Cambios cicatriciales del lóbulo superior derecho, sin cambios respecto a examen previo.